Tomografía computada de tórax

Hallazgos:
Árbol traqueo bronquial permeable. Patrón en mosaico pulmonar bilateral. No se observa imagen de condensación ni nódulos sospechosos. Dos nódulos sólidos de 4 mm en relación a banda cicatricial el segmento basalanteromedial del lóbulo inferior izquierdo, sin cambios con exámenes previos. (Imagen 219, 221). Dos pequeños nódulos de 4 mm en el mismo segmento (imágenes 214 y 223), sin cambios. Pequeño quiste aéreo en el segmento basal medial del lóbulo inferior derecho, inespecífico. Superficie pleural y pericardio sin alteraciones. Catéter de quimioterapia subclavio izquierda con su extremo distal en vena cava superior. Corazón de tamaño normal. Calcificaciones en aorta, coronarias y válvula mitral. Grandes vasos mediastínicos de calibre y trayecto normal. No se observa linfonodos mayores de 10 mm. Linfonodo paracardiaco derecho y retrocrurales derechos de hasta 7 mm, sin cambios. Esqueleto óseo sin lesiones traumáticas ni infiltrativas. Espondilosis multisegmentaria.

Impresión:
Pequeños nódulos pulmonares basales izquierdos de etiología indeterminada, sin cambios. Patrón en mosaico bilateral sugerente de patología de la vía aérea pequeña. Ateromatosis cálcica aortocoronaria.